TC de tórax

Hallazgos:
Árbol traqueo-bronquial principal permeable. No se observan focos de condensación ni nódulos sospechosos. Superficies pleurales y pericardio sin alteraciones. Corazón de tamaño normal. Grandes vasos mediastínicos son de trayecto y calibre normales. No se observan adenopatías mediastínicas por criterio de tamaño. Linfonodos hiliares y mediastínicos de hasta 8 mm en el eje corto. Pequeña hernia hiatal por deslizamiento. Esqueleto torácico sin lesiones traumáticas ni destructivas evidentes. Cambios postquirúrgicos en la región toracoabdominal izquierda, con resección de arcos costales.

Impresión:
Examen sin evidencia de diseminación de primario conocido en el tórax. Pequeña hernia hiatal.